Hallazgos: Árbol traqueo-bronquial principal permeable. Tubo endotraqueal, con extremo distal a 2 cm de la carina. Pulmones hipoinsuflados. Focos de condensación atelectasicos de ambos lóbulos inferiores y lóbulo medio. Superficies pleurales y pericardio sin alteraciones. Corazón aumentado de tamaño. Grandes vasos mediastínicos de trayecto y calibre normales. Placas de ateroma calcificadas en cayado aórtico. No se observan linfonodos mediastínicos aumentados de tamaño. Alambres de estereotomía, con múltiples fracturas.
Impresión diagnóstica: Focos de condensación atelectasicos de ambos lóbulos inferiores y lóbulo medio. Cardiomegalia.